Informe de TC de tórax

Hallazgos:
Vía aérea principal permeable. Bronquiectasias cilíndricas en lóbulo medio, língula y lóbulos inferiores. Masa pulmonar sólida de aproximadamente 71 x 45 mm que compromete principalmente el segmento basal posterior del lóbulo inferior izquierdo, con ocupación de los bronquios segmentarios a este nivel amputación de estructuras vasculares, contacta la superficie pleural. Nódulos pulmonares sólidos bilaterales de distribución aleatoria (al menos 10), de predominio periférico, el mayor en el segmento apical del lóbulo superior derecho de 8 mm. No se observa derrame pleural. Grandes vasos del mediastino permeables y de calibre conservado. Placas de ateroma parietales calcificadas aórticas. Troncos supraaórticos elongados. Corazón de tamaño conservado. Calcificación del anillo mitral. No se observa derrame pericárdico. Calcificaciones en arterias coronarias. No se observa adenopatías mediastínicas. Pequeño linfonodo hiliar izquierdo de 7 mm. Tiroides pequeña, heterogénea, con nódulos bilaterales. Leve acuñamiento anterior de T11. No se observa lesiones óseas infiltrativas.

Impresión diagnóstica:
Masa pulmonar del lóbulo inferior izquierdo de aspecto neoplásico. Nódulos pulmonares bilaterales compatibles con implantes secundarios. Ateromatosis aortocoronaria. Nódulos tiroideos. Leve acuñamiento anterior de T12.